TC de tórax
Hallazgos: Árbol traqueo-bronquial principal permeable. Focos retractiles de relleno alveolar en los lóbulos superiores, LM y segmentos superiores de ambos lóbulos inferiores, de distribución peribronquial, rodeados por opacidades en vidrio esmerilado. Pequeño nódulo de 4 mm en el segmento lateral del LM (imagen 194), sin cambios. No han aparecido nuevos nódulos. Superficies pleurales y pericardio sin alteraciones. Corazón de tamaño normal. Grandes vasos mediastínicos de trayecto y calibre normales. Placas de ateromas calcificadas en aorta y origen de vasos supra-aórticos. No se observan linfonodos mediastínicos aumentados de tamaño. Esqueleto torácico sin lesiones traumáticas ni infiltrativas evidentes. Cambios post-quirúrgicos en relación a tiroidectomía, con enfisema de partes blandas en la región cervical anterior y drenaje en el lecho tiroideo.
Impresión: Focos de condensación bilaterales peribronquiales de naturaleza inflamatoria-infecciosa. Pueden corresponder a focos de neumonia organizada. Nódulo pulmonar en el LM, de carácter inespecífico. Ateromatosis aortica. Cambios post-quirúrgicos de tiroidectomía.